Tomografía computada de tórax

Hallazgos:
Examen técnicamente adecuado, con buena opacificación de la arteria pulmonar y sus ramas. No se observan defectos de llene en el árbol arterial pulmonar compatibles con trombos. Tronco de la arteria pulmonar de 27 mm de diámetro. Relación VD/VI < 1. Ambos valores en rango normal. Grandes vasos mediastínicos sin alteraciones. Múltiples adenopatías mediastínicas y parahiliares, Masa pulmonar para hiliar derecha de hasta 32 mm, la cual rodea el bronquio para el lóbulo inferior derecho y lóbulo medio sin disminución significativa de su tamaño. En su interior presenta dos pequeñas calcificaciones excéntricas de 2 mm. Corazón de tamaño normal. Superficies pleurales y pericardio sin alteraciones. A nivel de la traquea se observa moderada cantidad de secreciones. Pulmones adecuadamente insuflados, sin imágenes de condensación. Imágenes hipodensas de ubicación centrilobulillar en ambos vértices pulmonares compatibles con enfisema. Nodulo de 5 mm a nivel del segmento apical del lóbulo superior derecho levemente lobulado, otro de 12 mm a nivel del segmento posterio, levemente especulado. A nivel del segmento basal lateral del lobulo inferior se observa otra imagen nodular de 8 mm. A izquieda a nivel del segmento inferior de la língula se observa otro nódulo de 6 mm. Esqueleto torácico sin lesiones.

Impresión:
Examen sin evidencias de tromboembolismo pulmonar. Masa pulmonar para hiliar derecha, probablemente de origen neoplásico que se sugiere evaluar en forma dirigida. Nódulos pulmonares bilaterales. Enfisema centrilobulillar apical bilateral. Adenopatías mediastínicas.